TC de tórax

Hallazgos:
Arbol traqueobronquial permeable. Grandes vasos del mediastino y sus principales ramas de calibre y trayecto conservado. Se observan calcificaciones parietales a nivel del cayado aórtico y aorta descendente. Cámaras cardiacas de amplitud conservada. Se observa calcificaciones a nivel de las arterias coronarias. No se evidencian focos de condensación pulmonar. Varios nódulos pulmonares bilaterales (al menos 14), de tamaño variable en un rango de 2 a 7 mm aproximadamente. Uno de ellos, en el segmento anterior del lobulo superior derecho se observa calcificado. Se observa una placa pleural calcificada de 3 cm de diámetro mayor a nivel yuxtafrénico derecho. No se observa derrame pleural ni neumotórax. No se observan linfonodos aumentados de tamaño a nivel mediastínico ni hiliar. En hemitórax izquierdo se observa el fondo gástrico herniándose a través de un defecto de Bochdalek, con fenómenos atelectásicos pulmonares adyacentes.

Impresión:
Nódulos pulmonares de aspecto indeterminado, a excepción de uno localizado en el segmento apical del lóbulo superior derecho que se encuentra calcificado, el cual es de aspecto benigno. Ateromatosis aórtica. Calcificaciones en arterias coronarias. Hernia de Bochdalek izquierda con fondo gástrico como contenido.